Hallazgos:
Árbol traqueo-bronquial principal permeable. No se observan focos de condensación. Aumento de atenuación en vidrio esmerilado de predominio basal, particularmente a izquierda asociado a algunas opacidades lineales subpleurales. Escasas bronquiectasias por tracción. No se observa panalización. En los cortes en espiración se observan algunas áreas de atrapamiento aéreo, especialmente en los lóbulos inferiores. Pequeños quistes enfisematosos derechos. Nódulos pulmonares bilaterales de 4 mm en segmento superior de LID (imagen 155), de 5 mm en segmento posterior de LID (imagen 171), de 4.6 mm en segmento posterior de LSD (imagen107), de 4.4 mm en segmento anterior de LSI (imagen 101) y 4.3 en segmento posterior de LII (imagen 240). No se observa derrame pleural ni pericárdico. Corazón de tamaño normal. Tronco de arteria pulmonar de 30 mm. Aorta torácica de trayecto y calibre conservado. Calcificaciones en la válvula aórtica.. Calcificaciones en arteria subclavia izquierda, y coronarias. No se observa linfonodos mediastínicos aumentados de tamaño. Cambios degenerativos en columna dorsal. Fracturas costales bilaterales antiguos. Lóbulo izquierdo de tiroides aumentado de tamaño, con descenso hacia mediastino superior y nódulo sólido heterogéneo de 24 x 27 mm con calcificación interior.

Impresión diagnóstica:
Signos de enfermedad intersticial con patrón inconsistente con UIP. Pequeños nódulos pulmonares, no mayores de 5 mm, de naturaleza indeterminada. Leve aumento de calibre de la arteria pulmonar. Valvulopatía aórtica. Ateromatosis coronaria. Bocio. Nódulo tiroideo.